Informe de TC de tórax
Hallazgos: Vía aérea principal permeable. No se observa focos de condensación. Nódulo pulmonar en vidrio esmerilado de 4 mm en língula. Nódulos sólidos de 3 mm paracisural derecho y de 2 mm en segmento basal lateral del lóbulo inferior izquierdo. No se observa derrame pleural. Grandes vasos mediastínicos de calibre y trayecto conservados. Corazón de tamaño normal. Masa sólida que impresiona ubicada en el espesor del músculo trapecio izquierdo, de bordes bien definidos, que mide aproximadamente 11 x 14 x 9 cm, de densidad heterogénea, sin calcificaciones, que realza tras la administración de medio de contraste endovenoso. Linfonodos cervicales inferiores y supraclaviculares bilaterales aumentados de tamaño hasta 9 mm.
Impresión diagnóstica: Masa sólida del plano muscular dorsal superficial izquierdo de aspecto neoplásico. Considerar lesión sarcomatosa. Linfonodos cervicales y supraclaviculares bilaterales levemente aumentados de tamaño. Nódulos pulmonares bilaterales, uno de ellos subsólido, de naturaleza indeterminada.